Tomografía computada de tórax
Hallazgos: Árbol tráqueo-bronquial principal permeable. Pulmones bien insuflados, sin imágenes de condensación ni nódulos. No se observa derrame pleural. Han disminuido significativamente los cambios inflamatorios periarticulares esternoclaviculares. En relación a segmento apical del lóbulo superior derecho, hacia la pared anterior del tórax, se identifica pequeña imagen hipodensa, 14 UH, en fase contrastada, con bordes obstusos en relación a la pleura, que mide 13 x 7 mm, de menor tamaño que en estudio previo (27 x 14 mm), adyacente a la 1° articulación costoesternal. Tres nódulos de 2, 3 y 6 mm en segmento lateral del lóbulo medio. Banda atelectásica lingular. No se observa linfonodos mediastínicos aumentados de tamaño. Grandes vasos mediastínicos de trayecto y calibre normal, permeables. El tronco de la pulmonar mide 26 mm, la aorta ascendente mide 36 mm y la descendente mide 22 mm. Corazón de tamaño normal. No se identifican cambios inflamatorios en relación a la articulación esternoclavicular y costoesternal afectada.
Impresión: Regresión parcial de signos inflamatorios en articulación esternoclavicular derecha. La imagen nodular en relación a la 1° articulación costoesternal presenta franca regresión respecto a examen anterior. Nódulos del lóbulo medio, de naturaleza indeterminada. Banda atelectásica lingular.